HALLAZGOS:
Vía aérea principal permeable. No se observa focos de condensación ni nódulos pulmonares sospechosos. Atelectasias en banda bibasales. No se observa derrame pleural. Grandes vasos mediastínicos de calibre normal. No se observa placas cálcicas ateromatosas en la aorta ascendente. Corazón de tamaño conservado. Calcificaciones en arterias coronarias. No se observa derrame pericárdico. Linfonodos mediastínicos normales. Esqueleto torácico sin lesiones destructivas. La mínima distancia entre la tabla interna del esternón y el pericardio es de 5 mm, medida en el cuerpo distal del esternón. Calcificaciones en ambos senos renales sugerentes de cálculos.

IMPRESIÓN:
Calcificaciones coronarias.